Informe de TC de tórax
Hallazgos: Árbol traqueo-bronquial principal permeable. Foco de condensación en los segmentos superior y basal posterior del lóbulo inferior derecho. Finas bandas atelectásicas hacia regiones posteriores y basales izquierdas. Superficies pleurales y pericardio sin alteraciones. Corazón de tamaño normal. Grandes vasos mediastínicos de trayecto y calibre normales. No se observan linfonodos mediastínicos aumentados de tamaño. No se observan lesiones óseas de aspecto agresivo. Nódulo mamario derecho en cuadrante superior externo, de 11 x 7 mm, parcialmente calcificado.
Impresión: Foco de condensación en lóbulo inferior derecho, concordante con neumonía en evolución. Nódulo mamario derecho parcialmente calcificado, se sugiere estudio dirigido.